DESCRIPCIÓN DE HALLAZGOS: Persiste disminución de calibre de la tráquea distal, de menor extensión que en examen previo, alcanzando a nivel de la carina un lumen de 2 mm de espesor (previamente sin lumen medible). Mayor calibre del lúmen del bronquio fuente derecho, bronquios lobares y para los segmentos basales y superior del LID, los que se encuentran permeables. La masa del segmento apical y posterior del LSD presenta leve menor tamaño, actualmente de 37 x 34 x 52 mm en sus diámetros anteroposterior, transverso y longitudinal respectivamente (previo 42 x 38 x 55 mm en los mismos ejes). Amputa el bronquio para el segmento posterior y contacta ampliamente la superficie pleural. Leve enfisema centrolobulillar y paraseptal sin cambios. Atelectasias subsegmentarias bibasales mayor a derecha. Conglomerado adenopático paratraqueal superior e inferior derecho de similar extensión, hasta 35 x 51 mm en sus diámetros anteroposterior y transverso. Adenopatías hiliares derechas de hasta 30 mm sin cambios. Adenopatías subcarinales y prevasculares de hasta 25 mm sin cambios. Conglomerado adenopático cervical de leve mayor tamaño, actualmente de 36 x 32 mm (previo de 30 x 24 mm). Ha aparecido derrame pleural leve a derecha, sin signos de tabicación y laminar a izquierda. Mínimo derrame pericárdico. Grandes vasos mediastínicos de calibre y trayecto normales. Leve ateromatosis cálcica aórtica. Reservorio de quimioterapia en región pectoral izquierda con catéter con extremo en insinuado en el extremo distal de la vena innominada izquierda, sin cambios. Esqueleto toráxico sin evidencia de lesiones traumáticas ni destructivas.
IMPRESIÓN: Masa pulmonar en LSD de aspecto neoplásico de leve menor tamaño que en examen previo. Adenopatías mediastincas e hiliares derechas sin cambios. Aumento de tamaño de conglomerado adenopático cervical derecho. Estenosis de la vía aérea de menor cuantía que en examen previo. Derrame pleural leve a derecha, laminar a izquierda. Derrame pericárdico leve. Enfisema pulmonar bilateral.